Informe de TC de tórax
Hallazgos: Tráquea y bronquios principales permeables. No se observa condensación ni nódulos pulmonares sospechosos. Superficies pleurales lisas. Corazón de tamaño normal. Pericardio sin alteraciones. Grandes vasos mediastínicos de calibre conservado, permeables. El tronco de la arteria pulmonar mide 22 mm. No se aprecian linfonodos mediastínicos aumentados de tamaño. Cambios post quirúrgicos en estómago. Aumento de densidad de la porción izquierda la vértebra C7, inespecífico, ya presente en TC de 2012.
Impresión diagnóstica: Examen sin cambios significativos.